Tomografía computada de tórax
Descripción de hallazgos: Vía aérea principal permeable, con algunas secreciones en los bronquios segmentarios y subsegmentarios del lóbulo inferior derecho. Tubo traqueal a 34 mm de la carina. Bronquiectasias quísticas aisladas en el segmento basal posterior del lóbulo inferior izquierdo. No se observa focos de condensación. Atelectasias subsegmentarias bibasales. Tenues opacidades en vidrio esmerilado centrolobulillares en el segmento posterior del lóbulo superior derecho y en el lóbulo inferior derecho. No se observa nódulos sospechosos. Leve derrame pleural bilateral mayor a izquierda. No se observa neumotórax. Grandes vasos del mediastino permeables y de calibre conservado. Corazón de tamaño normal. No se observa derrame pericárdico. Linfonodos mediastínicos de tamaño normal. Sonda enteral avanzada a abdomen. Catéter yugular derecho con extremo distal en vena cava superior. Esqueleto torácico sin lesiones de aspecto residual.
Impresión diagnóstica: Leve derrame pleural bilateral mayor a izquierda. Opacidades en vidrio esmerilado pulmonares derechas, que pueden ser de origen aspirativo. Bronquiectasias basales izquierdas.